INFORME DE TC DE TÓRAX
HALLAZGOS: Tráquea y bronquios permeables. No se observan imágenes de condensación ni nódulos pulmonares sospechosos. Finas bandas atelectásicas bibasales, sin cambios. No se observa derrame pleural. Corazón y grandes vasos sin variaciones. No se observan adenopatías hiliares o mediastínicas. Nódulo tiroideo izquierdo sin cambios significativos. Cambios degenerativos de columna dorsal.
IMPRESIÓN: Examen sin evidencias de diseminación secundaria del tórax.